Descripción de hallazgos: Árbol tráqueo bronquial principal permeable. Se observa hipodensidad en relación a las arterias segmentarias del segmento superior del LID, asociado a un área nodular parenquimatosa de 28 mm con centro hipodenso que puede corresponder a un infarto pulmonar, en este estudio no angioTC. Defecto de llene en arteria para la língula. Arteria pulmonar mide 28 mm y relación VD/VI menor a 1. Trombo de aspecto agudo en relación a la vena cava superior, que se extiende a la vena braquiocefálica izquierda Derrame pleural derecho leve y laminar a izquierda, con atelectasias en los segmentos posteriores de ambos lóbulos inferiores. El tronco braquiocefálico derecho no es evaluable. Cardiomegalia leve a expensas de ventrículo izquierdo. Pericardio sin alteraciones. Resto de los grandes vasos mediastínicos de calibre y trayecto conservado. Se observan múltiples linfonodos aumentado de tamaño, principalmente en el espacio paraaórtico, ventana aorto pulmonar y subcarinales, de diámetro menor máximo de 9 mm. Esqueleto torácico sin lesiones destructivas. Catéter venoso subclavio derecho con extremo distal insinuándose en aurícula derecha.
Impresión diagnóstica: Signos de tromboembolismo pulmonar segmentario, sin signos de sobrecarga ventricular derecha Foco de condensación en el segmento superior del LID que puede corresponder a un área de infarto pulmonar. Derrame pleural bilateral mayor a derecha. Trombosis aguda parcial de la vena cava superior y tronco braquiocefálico izquierdo. Adenopatías mediastínicas.